TC de tórax
Descripción de hallazgos: Examen limitado por artefacto de movimiento. Se logra una adecuada opacificación de la arteria pulmonar y sus ramas. Tronco de argeria pulmonar de calibre normal (2.2 cm). No se observan imágenes endoluminales sugerentes de trombosis. Arbol traqueo bronquial principal permeable. Pulmones bien insuflados. No observo nódulos pulmonares. Fina banda atelectásica basal izquierda. No se observa derrame pleural. Corazon de tamaño normal. No se observa derrame pericárdico. No se observa linfonodos mediastínicos mayores a 10 mm. Signos de espondiloartrosis de columna dorsal.
Impresión: Examen negativo para tromboembolismo pulmonar.